INFORME DE TC DE TÓRAX

DESCRIPCIÓN DE HALLAZGOS:
Árbol traqueo-bronquial principal permeable. Aumento atenuación en vidrio esmerilado y opacidades lineales periféricas subpleurales en el lóbulo inferior izquierdo que no estaba presente en el estudio anterior. Nódulos pulmonares sólidos de 3 mm en el segmento posterior del LSD y en el segmento medial del LM, sin cambios significativos. (imagen 96 y 161 respectivamente). Corazón de tamaño conservado. Calcificación del anillo valvular aórtico. Grandes vasos mediastínicos de trayecto y calibre conservado. Calcificaciones parietales en el arco aórtico. Leve cantidad líquido pericárdico, sin cambios. Ganglio paratraqueal derecho aumentada tamaño, sin cambios. No se observan lesiones óseas traumáticas ni destructivas. Leve cambio degenerativo de la columna dorsal.

IMPRESIÓN DIAGNÓSTICA:
Nódulos pulmonares derechos de tamaño estable. Aumento de atenuación en vidrio esmerilado en el lóbulo inferior izquierdo inespecífico, posiblemente inflamatorio.